Tomografía computada de tórax

Hallazgos:
Artefacto de movimiento respiratorio lo que limita en forma importante la calidad de la imagen. Tráquea y bronquios principales de impresionan y permeables. Parénquima pulmonar sin masas Engrosamiento de la paredes de los bronuios segmentarios basales bilaterales Focos de de condensación periférica en segmento inferior de la lìngula y ambos lóbulos inferiores. Placas calcificadas pleurales basales izquierdas. No se observa derrame pleural ni neumotórax. Tronco de arteria pulmonar de calibre conservado y permeable, midiendo hasta 25 mm. Defecto endoluminal periférico en la arteria para el lóbulo inferior derecho Aorta y vasos supraaórticos de calibre conservado y permeables. Ateromatosis cálcica de la aórta torácica.. Cámaras cardíacas de tamaño normal.

Impresión:
Engrosamiento de la paredes bronquiales de aspecto inflamatorio- infeccioso Focos de condensación periférica basales bilaterales de probable origen infeccioso Signos de TEP crónico con trombo excéntrico en la arteria para el lóbulo inferior derecho Placas calcificadas pleurales izquierdas, posiblemente en el contexto de exposición a asbesto. Ateromatosis aortica y de vasos supraaorticos.